TC de tórax
Hallazgos: Árbol traqueo-bronquial principal permeable. Pulmones adecuadamente insuflados, sin imágenes de condensación. Nódulo de 2 mm en segmento apicoposterior (imagen 33), calcificado y opacidad nodular de 3 mm en el lóbulo superior izquierdo (imagen 54), ambos sin cambios. Opacidades lineales subpleurales en el lóbulo superior izquierdo, con pequeñas imágenes quísticas en su espesor compatibles con secuelas de neumonitis actínica. Superficies pleurales y pericardio sin alteraciones. Corazón de tamaño normal. Grandes vasos mediastínicos de trayecto y calibre normales. No se observan linfonodos mediastínicos aumentados de tamaño. En la región cervical inferior adyacente al lóbulo tiroideo izquierdo se observa un ganglio que ha disminuido de tamaño, medía 12 mm y actualmente mide 8 mm. Fractura no desplazada de la décima costilla izquierda, consolidada. Esclerosis en la octava costilla izquierda en su aspecto lateral y anterior, sin cambios. Reservorio de quimioterapia en subcutáneo pectoral derecho con catéter con extremo distal en vena cava superior. Cambios quirúrgicos de la mama izquierda.
Impresión: Ganglios cervical inferior izquierdo de menor tamaño que en estudio previo. Pequeñas imágenes nodulares izquierdas, sin cambios respecto a estudio previo. Lesión esclerótica costal izquierda sin cambios.